TC de tórax
Descripción de hallazgos: Aorta torácica de calibre normal, no presenta alteraciones parietales que sugieran proceso inflamatorio, placas ateromatosas parcialmente calcificadas en el arco y aorta descendente, de superficie lisa y que no ocupan significativamente el lumen. No se observa flap de disección. Troncos supraaórticos de calibre y trayecto conservado, arterias bronquiales de calibre normal. En el segmento abdominal se demuestra tronco celiaco y arteria mesentérica superior de calibre conservado, placa ateromatosa blanda en el tercio proximal de la mesentérica superior que no estenosa el lumen. Arteria renal derecha permeable sin estenosis. Arteria renal izquierda presenta una estenosis significativa, estimada en alrededor de un 80 - 90% en su tercio proximal determinada por una placa ateromatosa blanda, hacia distal es permeable. Arteria mesentérica inferior permeable. Ambas arterias iliacas con ateromatosis parietal, leve ectasia de la derecha, sin alcanzar dilatación aneurismática. El riñón derecho es de calibre y grosor parenquimatoso normal mientras que el izquierdo se presenta disminuido de tamaño, de parénquima difusamente adelgazado, presentando un cálculo calicilar en el grupo inferior, de 7 mm. El realce del hígado y el bazo es de características normales y no hay signos de isquemia de asas intestinales. La arteria pulmonar es de calibre normal, sus ramas son permeables. Mínimo engrosamiento pericárdico. Corazón de tamaño normal. Arbol traqueobronquial principal permeable. No observo alteraciones de la densidad del parénquima pulmonar.
Impresión diagnóstica: Sin evidencias de compromiso vasculítico de la aorta ni sus ramas principales. Estenosis significativa de la arteria renal izquierda, atrofia renal izquierda. Litiasis renal izquierda. Hay ateromatosis moderada del arco y la aorta descendente.